Informe de TC de tórax
Hallazgos: Examen técnicamente adecuado, con buena opacificación de la arteria pulmonar y sus ramas. Se observan defectos de llene en arterias lobares y segmentarias que predominan en los lóbulos inferiores y el lóbulo medio, de aspecto agudo. Signos de sobrecarga derecha caracterizados por un aumento del diámetro de la arteria pulmonar que mide 31 mm asociado a un aumento del tamaño de las cámaras cardíacas derechas con relación VD/VI mayor a uno. Atelectasias basales bilaterales, mayor en el lóbulo inferior izquierdo. Superficies pleurales y pericardio sin alteraciones. Enfisema paraseptal paramediastínico bilateral e imagen quística de carácter inespecífico de 16 mm en el lóbulo medio. Aorta ascendente levemente dilatada, mide en su diámetro máximo 41 mm, aorta descendente de 39 mm. Ateromatosis aórtica. Resto de los vasos mediastínicos sin alteraciones. No se observan linfonodos mediastínicos aumentados de tamaño. Arbol traqueo-bronquial principal permeable. Fracturas costales bilaterales recientes. Sonda enteral avanzada a estómago y tubo traqueal bien situado. Catéter venoso con extremo distal a nivel del tronco braquiocefálico izquierdo.
Impresión: Tromboembolismo pulmonar bilateral lobar y segmentario, con signos de sobrecarga ventricular derecha. Atelectasias basales bilaterales Fracturas costales múltiples.